Tomografía computada de tórax
ANTECEDENTES CLÍNICOS: Melanoma en quimioterapia. Se dispone de exámenes previos para comparar, el último TC de tórax del 09/11/2016. HALLAGOS: Árbol traqueo-bronquial principal permeables. Atelectasias subsegmentarias bibasales. No se observa focos de condensación, ni nódulos pulmonares mayores a 4 mm. No se observa derrame pleural ni pericárdico. Corazón de tamaño normal. Grandes vasos mediastínicos de trayecto y calibre conservados. No se observan linfonodos mediastínicos aumentados de tamaño. Lesión del 7° arco costal anterior derecho, con componentes escleróticos y escaso componente de partes blandas, sin cambios significativos respecto a examen previo Pequeño foco de enostosis del 3° cuerpo vertebral. Esqueleto torácico sin otra lesiones óseas traumáticas ni infiltrativas.
Impresión: Lesión costal derecha sin cambios significativos.